Tomografía computada de tórax
Hallazgos: Vía aérea principal permeable, con secreciones en la tráquea y obstrucción del bronquio para el segmento posterior del lóbulo inferior izquierdo por secreciones. No se observa focos de condensación. Atelectasias subsegmentarias en el lóbulo inferior izquierdo. Opacidad nodular de 11 mm en el segmento superior del lóbulo inferior derecho. Se ha resuelto la opacidad nodular lingular. Pequeño nódulo de 4 mm en el segmento basal lateral del lóbulo inferior derecho (imagen 179). No se observa derrame pleural. Grandes vasos mediastínicos permeables y de calibre conservado. Corazón de tamaño normal. Leve derrame pericárdico. Linfonodos mediastínicos de tamaño normal. Sonda enteral avanzada a abdomen. Catéter yugular derecho con extremo distal en vena cava superior y catéter subclavio derecho con extremo distal en aurícula derecha. Esqueleto torácico sin lesiones infiltrativas.
Impresión diagnóstica: Atelectasias basales izquierdas, con obstrucción por secreciones del bronquio del segmento basal posterior del lóbulo inferior. Opacidad nodular del lóbulo inferior derecho, de naturaleza indeterminada. Leve derrame pericárdico.